Informe de TC de tórax

Descripción de hallazgos:
Extenso derrame pleural a izquierda con atelectasia global pasiva del lóbulo inferior. Derrame pleural derecho de leve a moderada cuantía, con atelectasia pasiva del parénquima pulmonar adyacente del lóbulo inferior. No se observa realce de las hojas pleurales. Grandes vasos mediastínicos de trayecto y calibre normales. No se observa linfonodos mediastínicos aumentados de tamaño. Cámaras cardíaca de tamaño normal. Catéter con su extremo distal en aurícula derecha. Tráquea y bronquios principales permeables. Pequeño nodulo tiroideo izquierdo hipondenso.